TC de tórax
Descripción de hallazgos: Árbol tráqueo-bronquial principal permeable. Pulmones bien insuflados, sin imágenes de condensación. Nódulos sólidos del lóbulo medio, de 4.5 en el segmento medial y de 3 mm en el segmento lateral. Nódulos sólidos del lóbulo inferior derecho, de 3 mm en relación con la cisura mayor y de 2 mm en el segmento basal lateral. Nódulos sólidos subpleurales del lóbulo inferior izquierdo, de 2 y 4 mm en el segmento basal anteromedial y de 3 mm en el segmento basal lateral. Nódulo cisural izquierdo de 3 mm. No se observa derrame pleural. No se observa linfonodos mediastínicos aumentados de tamaño. Grandes vasos mediastínicos de trayecto y calibre normal. Corazón de tamaño normal. No se observa derrame pericárdico.
Impresión diagnóstica: Pequeños nódulos sólidos bilaterales naturaleza indeterminada.